TC de tórax
Hallazgos: Movimiento respiratorio e hipoinsuflación pulmonar. Se ha retirado el tubo pleural izquierdo. Moderado hidroneumotórax izquierdo con escasas burbujas aéreas, de menor cuantía respecto a estudio previo, persistiendo un lóculo en el aspecto posterior del campo pulmonar que muestra áreas espontáneamente hiperdensas de aspecto hemático. Se ha resuelto gran parte del lóculo más anterior y lateral. Leve mejor insuflación del lóbulo superior izquierdo, persistiendo la atelectasia compresiva del lóbulo inferior y parcial del la língula. Se ha agregado moderado derrame pleural derecho, con atelectasias subsegmentarias en regiones posteriores del campo pulmonar derecho. No se han agregado focos de condensación. Engrosamiento de los septos, mayor hacia la base pulmonar izquierda y vidrio esmerilado difuso en ambos lóbulos superiores, que pueden ser de origen congestivo. Ateromatosis calcificada aortocoronaria y de vasos supraaórticos. Corazón de tamaño conservado. Válvula aórtica protésica. Pericardio fino, sin derrame. Adenopatía paratraqueal superior izquierda, que ha aumentado levemente de tamaño, mide 13 mm.. Catéter venoso epicutáneo derecho sin cambios. Resolución del enfisema partes blandas de la pared torácica izquierda. Esternotomía sin signos de complicación. Sonda enteral cursando por esófago torácico, con extremo distal infradiafragmático. Resto del estudio sin cambios.
Impresión: Hemo-neumotórax izquierdo moderado, persistiendo el lóculo del aspecto posterior del campo pulmonar izquierdo. Resolución significativa de la loculación más anterior y lateral. Se ha agregado moderado derrame pleural derecho. Leve aumento de tamaño de la adenopatía paratraqueal izquierda.